INFORME DE TC DE TÓRAX

HALLAZGOS:
Árbol traqueo-bronquial principal permeable. Pulmones adecuadamente insuflados, sin imágenes de condensación, opacidades en vidrio esmerilado ni nódulos mayores de 5 mm. Pequeño nódulo sólido de 4 mm (imagen 262) en el segmento basal lateral del LID, sin variaciones respecto a estudio de 2018, sin significancia patológica. Superficies pleurales y pericardio sin alteraciones. Corazón de tamaño normal. Grandes vasos mediastínicos de trayecto y calibre normales. No se observan linfonodos mediastínicos aumentados de tamaño. Esqueleto torácico sin lesiones de aspecto agresivo. Esteatosis hepática.

IMPRESIÓN DIAGNÓSTICA:
Examen sin evidencia tomográfica de neumonía. Esteatosis hepática.